Informe de TC de tórax
Descripción de hallazgos: Defecto de llene neto en rama segmentaria medial del LM, que no era evidente en angioTC de 30 de diciembre 2014. Arbol traqueobronquial principal permeable Atelectasias subsgmentarias basales. Opacidad plana en la cisura menor, posiblemente linfonodo. Cardiomegalia global, calcificacion severa del anillo mitral. No se observa derrame pericardico Diametro de la arteria pulmonar de 34 mm. Calcificaciones parietales del arco aortico y de coronarias. No se visualizan adenopatias mediastinicas No se observa derrame pleural. .
Impresión: Tromboembolismo pulmonar agudo en rama segmentaria. Cardiomegalia, calcificacion del anillo mitral. Signos de hipertensión pulmonar.